Informe de TC de tórax

Descripción de hallazgos:
Tráquea y ramas bronquiales izquierdas permeables. Bronquio fuente derecho-bronquial principal permeable. Bronquio fuente derecho, y bronquios del lóbulo inferior permeables, pero de pared irregular lo que sugiere infiltración. Bronquios del lóbulo superior, y medio, disminuidos de calibre y obstruidos hacia distal. Masa central de segmentos apical y posterior del LSD, de 4 cm. Disminución del volumen del campo pulmonar derecho, con opacificación y disminución de volumen del lóbulo medio y segmento posterior del lóbulo superior derecho. Se observa un patrón reticular con engrosamiento de los septos interlobulillares y peribroncovasculares, asociado a nódulos de distribución perilinfatica y áreas de vidrio esmerilado en segmentos aireados del campo pulmonar derecho. Se observan algunos nódulos pulmonares, el mayor de 5 mm en segmento inferior de la língula. Grandes vasos mediastínicos de trayecto normal. Aorta ascendente mide 35 mm y aorta descendente 26 mm, ateromatosis cálcica de la aorta. Raíz de arteria pulmonar mide 32 mm, con obstrucción de arteria interlobular y tronco anterior derechas. Corazón de tamaño normal. Leve derrame pericardico. Escaso derrame pleural derecho. Se observa linfonodo paraesofágico de 1,1 cm y adenopatías calcificadas parabronquiales derechas. Múltiples lesiones escleróticas en columna vertebral y esternon.

Impresión diagnóstica:
Compatible con neoplasia broncogenica diseminada, con una masa pulmonar del LSD, aspecto infiltrado de bronquio interlobar derecho, signos de linfangitis carcinomatosa derecha y condensación del LM. Adenopatias mediastínicas, nodulos pulmonares contralaterales y lesiones oseas escleroticas sugerentes de implantes. Leves derrames pleural derecho y pericardico.